Informe de TC de tórax
Hallazgos: Tráquea y bronquios principales permeables y de calibre normal. Opacidades lineales basales derechas que pueden ser atelectásicas subsegmentarias o residuales. Disección aórtica tipo B, con orificio de entrada a la altura del nacimiento de la arteria subclavia izquierda y que se extiende hacia distal hasta la arteria iliaca común izquierda, donde se observa el orificio de reentrada. La aorta ascendente es de aspecto normal, mide 3.7 cm de diámetro máximo. El máximo diámetro de la aorta descendente se observa en la región proximal, donde alcanza 3.8 cm. El lumen falso presenta flujo más lento que el lumen verdadero. La arteria mesentérica superior y arterias renales nacen a partir del lumen verdadero y el tronco celiaco a partir del lumen falso, todas estas ramas se observan permeables. Riñones bien perfundidos. Territorio vascular pulmonar de aspecto normal. No se observan linfonodos hiliares o mediastínicos aumentados de tamaño.
Impresión diagnóstica: Control disección aórtica tipo B.